Descripción de hallazgos: Vía aérea principal permeable. No se observan focos de condensación ni nódulos sospechosos. Nódulo de 3 mm calcificado basal izquierdo (imagen 206), benigno. Superficies pleurales sin alteraciones. Corazón de tamaño normal. Pericardio fino. Grandes vasos mediastínicos de trayecto calibre normal. No se observan adenopatías mediastínicas. Tampoco hay evidencia de lesiones óseas de aspecto agresivo. Cambios degenerativos multisegmentarios de la columna dorsal. Pequeño hemangioma del cuerpo vertebral T7.
Impresión: Sin hallazgos de significado patológico.